Tomografía computada de tórax
Hallazgos: Aorta torácica permeable, sin imágenes parietales espontáneamente hiperdensas. Raíz aórtica de calibre normal. By pass aorto aórtico extranatomico derecho que se extiende desde la aorta ascendente hasta la aorta descendente torácica distal, previo al hiato diafragmático, que se encuentra permeable y de calibre conservado, sin variaciones respecto a estudios previos. Pequeña calcificacion en aorta ascendente. El segmento de coartación presenta extensas calcificaciones parietales y un pseudo aneurisma a nivel del origen de rama intercostal derecha distal sin variación. Origen de los troncos supraaórticos permeables y de calibre conservado. Placa de ateromas mixtas en el arco aórtico. Tronco de la arteria pulmonar de calibre normal. Corazón de tamaño conservado. Calcificaciones en arterias coronarias. Linfonodos mediastínicos de tamaño normal. Vía aérea principal permeable. No se observa focos de condensación. Bandas parenquimatosas densas en lóbulo medio y lóbulos inferiores. No se observa derrame pleural. Aumento de tamaño del lóbulo tiroideo derecho, con algunas imágenes nodulares hipodensas. Alambres de cerclajes esternales continuos.
Impresión: Control de coartación aórtica operada, con by pass aorto aórtico permeable. Pequeño pseudo aneurisma de rama intercostal inferior, sin cambios. Ateromatosis cálcica aórtica y de arterias coronarias. Bocio nodular.